HALLAZGOS: Reservorio de quimioterapia en región pectoral derecha, con extremo distal insinuado a aurícula derecha. Árbol traqueo-bronquial principal permeable. No se observa focos de condensación ni nódulos sospechosos. Leve enfisema centrolobulillar, sin cambios. Superficies pleurales y pericardio sin alteraciones. No se observa derrame pleural. Corazón de tamaño normal. Grandes vasos mediastínicos de trayecto y calibre normales. No se observan linfonodos mediastínicos aumentados de tamaño. Nódulo hipodenso tiroideo izquierdo, sin cambios. Esqueleto torácico sin lesiones traumáticas ni infiltrativas evidentes.
IMPRESIÓN DIAGNÓSTICA: Leve enfisema pulmonar, de similar cuantía. Nódulo tiroideo izquierdo, sin cambios.